INFORME DE TC DE TÓRAX
DESCRIPCIÓN DE HALLAZGOS: Árbol traqueo-bronquial principal permeable. Pulmones con engrosamiento septal en ambas bases pulmonares asociado a opacidades de vidrio esmerilado en los segmentos declives de ambos lóbulos inferiores. No se identifican condensación ni nódulos pulmonares mayores de 5 mm de diámetro. Leve derrame pleural bilateral. Pericardio sin alteraciones. Corazón aumentado de tamaño a expensas de cavidades izquierda. Ateromatosis cálcica aortocoronaria. Tronco de la arteria pulmonar aumentado de calibre, mide 34 mm de diámetro Resto de grandes vasos mediastínicos de trayecto y calibre normales. Linfonodos paratraqueal inferior y superior derechos aumentado de tamaño de 10 y 13 mm respectivamente. Esqueleto torácico sin lesiones traumáticas ni destructivas evidentes..
IMPRESIÓN: Hallazgos tomográficos atípicos para neumonía por COVID- 19. Leve derrame pleural bilateral. Engrosamiento septal y opacidades de esmerilado que pueden corresponder a signos de congestión pulmonar Leve engrosamiento de las paredes de los bronquios perihiliares de probable origen inflamatorio-infeccioso Aumento de calibre de la arteria pulmonar lo que puede ser secundario a hipertensión pulmonar. Corazón aumentado de tamaño. Adenopatías paratraqueales derechas Ateromatosis aortocoronaria.